TC de tórax
Descripción de hallazgos: Examen limitado por artefacto de movimiento. Árbol traqueo-bronquial principal permeable. Ascenso diafragmático derecho. Focos de condensación en segmentos posteriores de ambos lóbulos inferiores de predominio a derecha, con bandas atelectásicas subsegmentarias asociadas. Superficies pleurales y pericardio sin alteraciones. Corazón de tamaño aumentado. Grandes vasos mediastínicos de trayecto normal. Tronco de la arteria pulmonar de calibre aumentado, mide 35mm. Ateromatosis cálcica aorto coronaria. No se observan linfonodos mediastínicos aumentados de tamaño. Esqueleto torácico sin lesiones traumáticas ni infiltrativas evidentes. Espondilosis dorsal.
Impresión: Focos de condensación en segmentos posteriores de ambos lóbulos inferiores de predominio a derecha. Signos de hipertensión pulmonar, caracterizada por dilatación del tronco de la arteria pulmonar. Cardiomegalia. Congestión pulmonar. Ateromatosis cálcica aorto coronaria.